TC de tórax

Descripción de hallazgos:
Árbol tráqueo-bronquial principal permeable. Grandes vasos mediastínicos de trayecto y calibre normal. Pequeños nódulos pulmonares calcificados de aspecto benigno, no mayores de 4 mm de diámetro, en el segmento superior de ambos lobulos inferiores y en el segmento basal posterior del lobulo inferior izquierdo. Bula de 4 cm de diámetro en el segmento lingular inferior. No se observa derrame pleural. No se observa linfonodos mediastínicos aumentados de tamaño. Corazón de tamaño normal.

Impresión:
Pequeños nodulos pulmonares calcificados de aspecto benigno.